HALLAZGOS:
Árbol tráqueo-bronquial principal permeable. Grandes vasos mediastínicos de trayecto y calibre normal. Pulmones bien insuflados, sin sombras de condensación. Nódulo periférico de 2 mm de diámetro en el segmento basal lateral del lobulo inferior derecho, sin variaciones. No se observa derrame pleural. No se observa linfonodos mediastínicos aumentados de tamaño. En relación a examen previo (octubre 2010) ha desaparecido el derrame pericárdico. Calcificaciones coronarias en circunfleja, descendente anterior y derecha.

IMPRESIÓN DIAGNÓSTICA:
Pequeño nódulo pulmonar de naturaleza indeterminada estable en tamaño. Calcificaciones en arterias coronarias.